INFORME DE TC DE TÓRAX

HALLAZGOS:
Examen técnicamente adecuado con buena opacificación de las arterias pulmonares y sus ramas. No se observa defectos de llene en el árbol arterial pulmonar compatible con trombos. Tronco de la arteria pulmonar mide 24 mm de diámetro. Cámaras cardíacas de tamaño conservado, con relación VD-VI menor de 1. Restantes vasos mediastínicos de calibre y trayectos habituales. No se identifica linfonodos mediastínicos aumentados de tamaño. Superficies pleurales y pericardio sin alteraciones. Árbol tráqueo-bronquial principal permeable. Opacidad nodular en vidrio esmerilado en el segmento ápico-posterior del lóbulo superior izquierdo de 6 mm (imagen 74), otra en el segmento superior del lóbulo inferior derecho de 4 mm (imagen 138) y una de 10 mm en el lóbulo inferior izquierdo (imagen 205). No se identifica nódulos sólidos. Esqueleto torácico sin lesiones destructivas. Esteatosis hepática difusa.

IMPRESIÓN DIAGNÓSTICA:
Examen sin evidencias de tromboembolismo pulmonar. Opacidades nodulares en vidrio esmerilado bilaterales, inespecíficas.